TC de tórax
Descripción de hallazgos: Vía aérea principal permeable. Leve ascenso del hemidiafragma derecho. No se observa focos de condensación. Tenue opacidad en vidrio esmerilado en la región medial del lóbulo inferior derecho, inespecífica. Enfisema paraseptal y centrolobulillar bilateral, de predominio en lóbulos superiores. Persisten algunos nódulos pulmonares bilaterales, el mayor de 4 mm en el segmento anterior del lóbulo superior derecho, que no han variado de tamaño respecto a estudio previo. Opacidades nodulares parcialmente calcificadas basales izquierdas, asociada a fenómenos atelectásicos en el lóbulo inferior, de aspecto cicatricial, sin cambios. No se observa derrame pleural. Grandes vasos mediastínicos de calibre conservado, con placas de ateroma parcialmente calcificadas parietales aórticas y en tronco supraaórticos. Corazón de tamaño normal. Linfonodos mediastínicos de tamaño normal. Nódulo hipodenso tiroídeo izquierdo de 12 mm, sin cambios. Pequeña hernia hiatal por deslizamiento. Dispositivo marcapasos en pared torácica anterior izquierda, con electrodos en aurícula y ventrículos derechos. Nódulo suprarrenal derecho de 18 mm.
Impresión diagnóstica: Enfisema pulmonar. Nódulos pulmonares bilaterales estables en tamaño. Ateromatosis cálcica aórtica y de troncos supraaórticos. Nódulo tiroídeo izquierdo.